Tomografía computada de tórax
Hallazgos: Árbol traqueo-bronquial principal permeable. Pulmones adecuadamente insuflados, sin imágenes de condensación. Persiste el nódulo en el segmento basal lateral del lóbulo inferior derecho, el cual mide 4 mm y no presenta cambios (imagen 206). No han aparecido otros nódulos. Superficies pleurales y pericardio sin alteraciones. Corazón de tamaño normal. Grandes vasos mediastínicos de trayecto y calibre normales. Catéter de quimioterapia pectoral derecho con extremo distal en vena cava superior. No se observa linfonodos mediastínicos aumentados de tamaño. Esqueleto torácico sin signos de lesión infiltrativa. Espondilosis dorsal.
Impresión diagnóstica: Pequeño nódulo pulmonar en el lóbulo inferior derecho, sin cambios respecto a estudio previo.